Tomografía computada de tórax
Descripción de hallazgos: Árbol traqueo bronquial principal permeable. Nódulos pulmonares subsólidos en lóbulo superior izquierdo de hasta 3 mm, en lóbulo superior derecho de 5 mm y lóbulo medio de hasta 7 mm, sin variaciones significativas respecto a estudio previo. Nódulo sólido de 4 mm en el lóbulo medio, sin cambios. No se observan focos de condensación. Superficies pleurales y pericardio sin alteraciones. Aorta torácica y arteria pulmonar de calibre conservado. Arteria subclavia derecha aberrante retroesofágica como variante anatómica. Corazón de tamaño normal. Linfonodos hiliares y mediastínicos de tamaño normal. Pequeñas imágenes de menor densidad ósea en los cuerpos vertebrales de aspecto no agresivo y sin cambios. Lesión hipodensa de 25 mm en la periferia del segmento hepático VIII, sin cambios. Lesión hipodensa parcialmente visualizada de 11 mm renal derecha, sin cambios.
Impresión: Nódulos pulmonares sin variaciones significativas.